Hallazgos:
Adecuada opacificación de la arteria pulmonar y sus ramas. No se observa defectos de llene en el árbol arterial pulmonar compatibles con trombos. Tronco de la arteria pulmonar de calibre aumentado, mide 36 mm. Cámaras cardíacas de tamaño aumentado, a expensas de aurícula y ventrículo derechos. Calcificaciones coronarias. Dilatación de la aorta ascendente de hasta 43 mm, sin cambios. Ateromatosis cálcica aórtica. No se observa linfonodos mediastínicos aumentados de tamaño. Disminución significativa del derrame pericárdico. Moderado derrame pleural a derecha y leve a izquierda. Árbol traqueo-bronquial principal permeable. Tubo traqueal con extremo distal a 27 mm de la carina. Artefacto por movimiento respiratorio hacia las bases pulmonares. Extenso compromiso del parénquima pulmonar con aumento de la densidad difusa en vidrio esmerilado bilateral, mayor hacia los lóbulos superiores y lóbulo medio, no visible en estudio previo. Atelectasias subsegmentarias en lóbulos inferiores. Esqueleto torácico sin lesiones infiltrativas evidentes. Posible secuela traumática del 4to arco costal anterior izquierdo.

Impresión:
Examen sin evidencia de tromboembolismo pulmonar. Vidrio esmerilado difuso bilateral que puede corresponder a edema y/o cuadro inflamatorio sobreagregado. Disminución significativa del derrame pericárdico. Signos tomográficos de hipertensión pulmonar. Derrame pleural bilateral, moderado a derecha y leve izquierda. Dilatación de aorta ascendente. Ateromatosis aortocoronaria.